Tomografía computada de tórax
Hallazgos: Árbol traqueo-bronquial principal permeable. Pulmones sin imágenes de condensación ni nódulos sospechosos. Persiste la disminución de volumen del lóbulo medio, con engrosamiento y menor calibre del bronquio respectivo, sin cambios. Quiste aéreo de 9 mm en el LII, sin cambios. Superficies pleurales y pericardio sin alteraciones. Corazón de tamaño normal. Grandes vasos de trayecto y calibre normales. Placas ateromatosas calcificadas aórticas, de vasos supraaórticos y coronarios. No se observa linfonodos aumentados de tamaño. Esqueleto torácico sin lesiones traumáticas ni infiltrativas.
Impresión: Atelectasia parcial del lóbulo medio, sin cambios. Ateromatosis aortocoronaria.